Tomografía computada de tórax

Descripción de hallazgos:
Se logra adecuado contraste a nivel de arteria pulmonar y sus ramas segmentarias. No se identifican defectos de llenado endoluminales compatibles con trombos. Arteria pulmonar de calibre normal, mide hasta 22 mm de diámetro máximo. Reflujo de medio de contraste hacia vena cava inferior. Aorta toráxica, troncos arteriales supra aorticos y arteria pulmonar de calibre normales y permeables. Algunas placas aorticas parietales calcificadas. Corazón aumentado de tamaño a expensas principalmete de aurícula y ventrículo derechos, sin derrame pericardico. Árbol tráqueo-bronquial principal de calibre normal y permeable. Extensas opacidades por retículo intralobulillar, bilateral, asimétrico, central y periférico asociado a bronquíoloectasias por tracción , nódulos centrolobulillares y mosaicismo ¿alveolitis extrínseca? algunas zonas de enfisema centrolobulillar. No hay derrame pleural ni neumotórax. Linfonodos paratraqueles superiores derechos de hasta 12 mm.

Impresión:
Examen negativo para tromboembolismo pulmonar actual. Enfermedad pulmonar difusa con elementos de fibrosis. Cardiomegalia. Ateromatosis calcica de aorta abdominal.